HALLAZGOS:
Árbol traqueo-bronquial principal permeable. Pulmones adecuadamente insuflados, sin imágenes de condensación. No se observa nódulos sospechosos. Superficies pleurales y pericardio sin alteraciones. Corazón de tamaño normal. Grandes vasos mediastínicos de trayecto y calibre normales. No se observa linfonodos mediastínicos aumentados de tamaño. Numerosas lesiones osteoblásticas tenues en costillas, esternón y en cuerpos vertebrales.

IMPRESIÓN DIAGNÓSTICA:
Compromiso osteoblástico del esqueleto torácico, que pudiera ser secundario.